DESCRIPCIÓN DE HALLAZGOS:
Árbol traqueo bronquial principal permeable. Extenso compromiso pulmonar difuso caracterizado por la presencia panalización y áreas de retículo con distribución con gradiente ápico-basal, predominantemente subpleural, con compromiso de recesos costofrénicos. Dicho compromiso se asocia a bronquiectasias por tracción y escaso vidrio esmerilado. Mínimo enfisema paraseptal. No se observa nódulos sospechosos. No se observa derrame pleural ni neumotórax. Grandes vasos de calibre y trayecto conservados. Corazón de tamaño conservado. Calcificación parietal de arco aórtico, aorta descendente, arterias coronarias y válvula aórtica. Linfonodos paratraqueales superiores derechos e inferiores bilaterales y subaórticos de hasta 14 mm. No se observan lesiones óseas traumáticas ni destructivas. Cambios degenerativos en la columna dorsal.

IMPRESIÓN DIAGNÓSTICA:
Enfermedad intersticial difusa fibrótica, con patrón consistente con UIP. Adenopatías mediastínicas, inespecíficas. Ateromatosis aórtica y coronaria.